TOMOGRAFÍA COMPUTADA DE TÓRAX

DESCRIPCIÓN DE HALLAZGOS:
Se observa importante disminución de las opacidades difusas que comprometían ambos pulmones. En algunas zonas han aparecido pequeñas formaciones quísticas y/o bronquiolectasias, las que indican algún grado de organización. Hacia las bases pulmonares persiste un patrón de engrosamiento septal. No se observa derrame pleural. No se observan linfonodos mediastínicos mayores de 10 mm en el eje menor. Las estructuras vasculares mediastínicas no presentan alteraciones. La imagen nodular más confluente que se observaba en la língula ha reducido su tamaño, de 16 mm a 11 mm.